Tomografía computada de tórax

Hallazgos:
Árbol traqueo-bronquial principal permeable. Tenue enfisema centrolobulillar apical bilateral. No se observan imágenes de condensación ni nódulos mayores de 4 mm. Superficies pleurales y pericardio sin alteraciones. Corazón de tamaño normal. Grandes vasos mediastínicos de trayecto y calibre normales. Ateromatosis aórtica y coronaria. No se observan linfonodos mediastínicos aumentados de tamaño. Esqueleto torácico sin lesiones traumáticas ni infiltrativas evidentes. Lesión de estirpe lipomatosa en la región infraespinosa izquierda, de 33 x 12 mm.

Impresión:
Ateromatosis aórtica y coronaria. Leve enfisema pulmonar. Lesión de estirpe lipomatosa de la pared torácica.